TC de tórax
Hallazgos: Árbol traqueo-bronquial principal permeable. Engrosamiento del intersticio bronquial bilateral. No se observa focos de condensación. Engrosamiento septal liso bilateral, mayor hacia las bases pulmonares. Tenues opacidades en vidrio esmerilado, parcheadas, que pueden estar en contexto de cuadro congestivo. Leve derrame pleural bilateral, mayor a derecha. Corazón levemente aumentado de tamaño a expensas de cámaras cardíacas izquierdas. Ateromatosis coronaria. No se observa derrame pericárdico. Grandes vasos mediastínicos de calibre conservado. Placas de ateroma calcificadas aórticas y vasos supraaórticos. Fractura por aplastamiento de la plataforma superior del cuerpo vertebral de T11, de aspecto no reciente. Cambios degenerativos dorsales. En segmentos visibles del abdomen se observan cálculos en vesícula biliar de hasta 14 mm.
Impresión: Signos de congestión pulmonar. Tenues opacidades pulmonares bilaterales en vidrio esmerilado , que pueden estar en contexto de congestión pulmonar. Leve derrame pleural bilateral. Leve cardiomegalia. Ateromatosis aórtica, supra aórticas y coronarias. Colecistolitiasis.